TOMOGRAFÍA COMPUTADA DE TÓRAX

HALLAZGOS:
Adecuado contraste de arteria pulmonar y ramas principales. No se observan defectos de llene sugerentes de trombos. Arteria pulmonar y ramas pulmonares principales aumentadas de calibre, el tronco mide aproximadamente 32 mm. Corazón de tamaño conservado, con una relación VD-VI menor a 1. Calcificaciones en arterias coronarias. Aorta ascendente mide hasta 40 mm de diámetro, presenta placas de ateroma parcialmente calcificadas y se encuentra elongada, así como los troncos supraaórticos. Linfonodos mediastínicos e hiliares de tamaño normal. Vía aérea principal permeable. No se observan focos de condensación. Tenues opacidades en vidrio esmerilado pulmonar bilaterales peribroncovasculares, mayores a derecha. Tenues densidades micronodulares periféricas en los lóbulos superiores, de predominio a derecha. Nódulo pulmonar calcificado de 8 mm en el segmento posterior del lóbulo superior derecho, benigno. No se observa derrame pleural. Extensos cambios degenerativos en la columna dorsal. Calcificaciones en el plano muscular de hombro izquierdo. Imágenes hipodensas de aspecto quístico en hígado y riñones e imagen quística de 47 mm adyacente a la cola del páncreas.

IMPRESIÓN DIAGNÓSTICA:
Examen sin evidencias de tromboembolismo pulmonar. Signos sugerentes de hipertensión pulmonar. Ateromatosis cálcica aórtica, de troncos supraaórticos y de arterias coronarias.